Descripción de hallazgos: Examen técnicamente adecuado, con una buena opacificación de la arteria pulmonar y sus ramas. No se observan defectos de llene en el árbol arterial pulmonar compatibles con trombos. El tronco de la arteria pulmonar mide 32 mm. Cámaras cardíacas de tamaño conservado, con relación VD /VI menor a 1. Calcificación de arterias coronarias. Grandes vasos mediastínicos de trayecto y calibre normales. Placas de ateroma parcialmente calcificadas en aorta ascendente, arco aórtico y descendente. Placas parcialmente calcificadas en troncos supraaórticos. Adenopatías mediastínicas a nivel de subcarinal de hasta 13 mm. Adenopatías hiliares derechas de hasta 13 mm. Adenopatías retrocrurales de 11 mm. No se observa derrame pericárdico. Leve derrame pleural derecho y laminar izquierdo. Árbol traqueo- bronquial principal permeable. Aumento del diámetro anteroposterior de la tráquea. No se observa focos de condensación. Múltiples nódulos y masas pulmonares bilaterales de distribución aleatoria, la de mayor tamaño mide 35 mm en la base pulmonar izquierda. Moderado de enfisema centrolobulillar y paraseptal bilateral, de predominio en lóbulos superiores. Lesión osteolítica con densidad de partes blandas en cuerpo vertebral T10.
Impresión diagnóstica: Examen sin evidencia de tromboembolismo pulmonar. Nódulos pulmonares bilaterales y lesión osteolítica vertebral compatibles con implantes secundarios. Leve derrame pleural derecho y laminar izquierdo. Adenopatías mediastínicas, hiliares derechas y retrocrurales. Moderado enfisema pulmonar. Ateromatosis aorto-coronaria y de troncos supraaórticos.